Informe de TC de tórax
Hallazgos: El árbol tráqueo bronquial principal se observa permeable. Volúmenes pulmonares normales. No se observa signos de enfermedad intersticial. No se observa foco de condensación. Estructuras vasculares mediastínicas sin alteraciones. No se observa linfonodos mediastínicos aumentados de tamaño. Cámaras cardíacas de tamaño normal. No se observa derrame pericárdico. Nódulo periférico de 4 mm. de diámetro en el segmento anterior del lóbulo superior izquierdo. Pequeños nódulos adosados a la superficie pleural y la cisura menor, posiblemente linfonodos intrapulmonares.
Impresión: Pequeño nódulo pulmonar de naturaleza indeterminada en el segmento anterior del lóbulo superior izquierdo.